Hallazgos:
Tráquea y bronquios permeables y de calibre normal. Opacidades lineales irregulares periféricas en ambos campos pulmonares asociados a algunos focos de aumento de densidad en vidrio esmerilado, de leve predominio inferior. En el lóbulo medio se observan pequeñas bronquiolectasias por tracción. No se observan focos de consolidación ni nódulos. Superficies pleurales normales. Grandes vasos de configuración y calibre conservado. Placas de ateroma calcificadas en aorta y arterias coronarias. Linfonodos mediastínicos de tamaño normal, algunos de ellos parcialmente calcificados.

Impresión:
Signos de leve enfermedad pulmonar intersticial sin características de UIP. Podría corresponder a una NSIP. Arterioesclerosis aórtica y coronaria.